TC de tórax
Descripción de hallazgos: Tráquea y bronquios principales permeables, de calibre conservado. Tenues áreas parcheadas de vidrio esmerilado, predominantemente en lóbulos inferiores, con algunos de aspecto nodular centroacinar. Escasas reticulaciones finas subpleurales en ambos campos pulmonares, con algunas bronquiolectasias. Nódulos bilaterales, el mayor de ellos de base pleural en el LII (10 mm), sin cambios. No se observan focos de condensación. Arteria pulmonar de calibre conservado, mide 24 mm. La aorta ascendente mide 42 mm. La porción descendente se observa dilatada en su tercio medio con un diámetro de 44 mm, parcialmente trombosada. Divertículo a la altura del istmo aórtico. Linfonodos mediastínicos, hiliares y parietales sin variaciones. Corazón de tamaño normal. Pleura y pericardio sin alteraciones. Estructura ósea sin alteraciones.
Impresión diagnóstica: Enfisema asociado a areas de vidrio esmerilado, con escasa de fibrosis, que pueden estar en contexto de enfermedad pulmonar asociada al tabaco. Nódulos pulmonares de naturaleza indeterminada, sin cambios al comparar con examen anterior. Linfonodos mediastínicos e hiliares aumentados de tamaño sin cambios. Dilatación de aorta ascendente y descendente, esta última parcialmente trombosada, sin variaciones significativas.